Informe de TC de tórax

Descripción de hallazgos:
Árbol traqueo-bronquial principal permeable. No se observa focos de condensación ni nódulos sospechosos. Persisten las impactaciones mucosas parcialmente calcificadas en los segmentos apical y posterior del lóbulo superior derecho, sin cambios. No se observa derrame pleural ni pericárdico. Corazón de tamaño normal. Grandes vasos mediastínicos de trayecto y calibre normales. Persiste la discreta dilatación de las arterias bronquiales previamente descrita. No se observa adenopatías hiliares, mediastínicas ni axilares. Esqueleto torácico sin lesiones traumáticas ni infiltrativas evidentes.

Impresión:
Examen sin evidencias de diseminación torácica.